HALLAZGOS:
La aorta ascendente tiene calibre de 37 mm, no presenta calcificaciones. Hay moderada calcificación ateromatosa del arco y segmento descendente de la aorta torácica. Calcificación ateromatosa severa de los tres vasos coronarios. Corazón de tamaño global conservado. No hay contacto directo de estructuras cardio vasculares mayores con la cara posterior del esternón. No observo linfoadenopatías hiliares ni mediastínicas. Tráquea y grandes bronquios permeables. Pulmones poco insuflados, con alteración difusa de la arquitectura caracterizado por opacidad reticulares finas de distribución preferente basal periférica asociado a bronquiectasias por tracción. Nódulo pulmonar espiculado de 12 mm en el lóbulo inferior derecho, asociado a bronquiectasias. No observo alteración de la pleura ni el pericardio.

IMPRESIÓN DIAGNÓSTICA:
Nódulo del lóbulo inferior derecho, se sugiere controlar con tomografía computada en 6 semanas y de persistir considerar sospechoso de lesión neoplásica. Ateromatosis cálcica aortocoronaria. Enfermedad pulmonar difusa con elementos de fibrosis, patrón de posible UIP.